Hallazgos:
Se obtiene contraste adecuado de la arteria pulmonar y sus ramas. El tronco de la arteria pulmonar se observa de calibre normal. No se observa defectos de llene sugerente de trombo hasta ramas segmentarias. Derrame pleural de escasa cuantía a izquierda con fenómenos de atelectasia pasiva en el parénquima pulmonar adyacente. Cámaras cardiacas de tamaño normal. Relación ventrículo derecho, ventrículo izquierdo menor a 1. No se observa derrame pericárdico. No se observa dilatación de las arterias bronquiales.